INFORME DE TC DE TÓRAX
HALLAZGOS: Árbol tráqueo-bronquial principal permeable. Grandes vasos mediastínicos de trayecto y calibre normal. La aorta ascendente mide 34 mm y la descendente 21 mm. Pulmones bien insuflados. Presenta múltiples nódulos pulmonares distribuidos difusamente en ambos campos pulmonares. Se miden 3 de ellos ubicados en los siguientes segmentos: Anterior de LSD: 13 mm. Língula: 20 mm. Basal anteromedial: 16 mm Leve derrame pleural bilateral. No se observan signos de neumotórax. Adenopatías mediastínicas de ubicación ventana aorto-pulmonar, paratraqueales y subcarinales, algunas con centro necrótico. Adenopatías hiliares bilaterales. Corazón de tamaño normal.
IMPRESIÓN: Metástasis pulmonares múltiples. Derrame pleural bilateral. Adenopatías mediastínicas e hiliares bilaterales